TC de tórax

Descripción de hallazgos:
Examen técnicamente adecuado, con buena opacificación de la arteria pulmonar y sus ramas. No se observan defectos de llene en el árbol arterial pulmonar compatibles con trombos. Opacificación precoz de venas suprahepáticas y porta. Tronco de la arteria pulmonar de 28 mm de diámetro. Corazón aumentado de tamaño, en particular la aurícula derecha y ventrículo izquierdo. Grandes vasos mediastínicos sin alteraciones. No se observan linfonodos mediastínicos aumentados de tamaño. Superficies pleurales y pericardio sin alteraciones. Árbol traqueo-bronquial principal permeable. Derrame pleural derecho de leve a moderada cuantía, asociado a atelectasia de los segmentos basales. Parénquima pulmonar sin imágenes de condensación ni nódulos mayores de 3 mm.Pequeños focos quísticos con contenido aéreo en el vértice pulmonar derecho.

Impresión:
Examen sin evidencias de tromboembolismo pulmonar. Derrame pleural derecho.